Antecedentes clínicos: Estenosis aórtica. No se cuenta con exámenes previos.
Hallazgos: Vía aérea principal permeable, de paredes engrosadas. Opacidades reticulares y bronquiolectasias por tracción pulmonares bilaterales, de predominio periférico, sin claro gradiente craneocaudal, con engrosamiento septal, sin panalización. Esto se acompaña de focos de condensación y vidrio esmerilado peribroncovasculares y periféricos que comprometen todos los lóbulos pulmonares, especialmente los lóbulos inferiores. Derrame pleural laminar bilateral. Dilatación del tronco arteria pulmonar hasta 36 mm. Calcificaciones parietales aórticas y en troncos supraaórticos, sin compromiso de la aorta ascendente. Corazón aumentado de tamaño. Extensas calcificaciones en el plano valvular aórtico. Score de calcio en válvula aórtica de 5544,3 UH. Pequeña calcificación en el seno de Valsalva derecho. Linfonodos mediastínicos de hasta 10 mm. Esqueleto torácico sin lesiones destructivas. Calcificaciones en el lóbulo hepático derecho.
Impresión: Enfermedad pulmonar difusa con elementos de fibrosis. Las condensaciones y el vidrio esmerilado pueden corresponder a cuadro inflamatorio sobreagregado y/o traducir neumonía organizada. Signos de valvulopatía aórtica. Cardiomegalia. Dilatación del tronco arteria pulmonar. Derrame pleural laminar bilateral.